Informe de TC de tórax

Descripción de hallazgos:
Adquisición en espiración. Pulmones hipoinsuflados. Árbol traqueobronquial principal permeable. No se identifican focos de condensación ni nódulos sospechosos. Leve derrame pleural bilateral. No se observa neumotórax. Corazón de tamaño normal. Calcificaciones coronarias. No se observa derrame pericárdico. Grandes vasos mediastínicos de calibre normal. El tronco de la arteria pulmonar mide 28 mm. Mínima ateromatosis cálcica del arco aórtico y aorta descendente. No se observan adenopatías mediastínicas. Signos de edema del tejido adiposo subcutáneo de la pared toracoabdominal, con un bolsillo de líquido sin pared definida en el flanco derecho de aproximadamente 55 x 29 mm. Osteólisis de las plataformas vertebrales adyacentes al disco intervertebral L2-L3, espacio que se encuentra aumentado de amplitud. Catéter venoso central yugular derecho, con extremo distal en VCS. Sonda enteral avanzada hasta estómago. Pequeños nódulos calcificados en ambas mamas.

Impresión:
Derrame pleural bilateral leve. Ateromatosis aortocoronaria. Signos de espondilodiscitis lumbar.